Tomografía computada de tórax
Hallazgos: Árbol tráqueo-bronquial principal permeable. Grandes vasos mediastínicos de trayecto y calibre normal. Calcificaciones parietales aórticas. Importante disminución de volumen del lobulo superiro derecho, con reemplazo global del parénquima por bronquiectasias saculares. LMS y LID hiperinsuflados por compensación. No se observa derrame pleural. No se observa linfonodos mediastínicos aumentados de tamaño. Corazón de tamaño normal.
Impresión: Atelectasia cicatricial y bronquiectasias saculares del LSD.